HALLAZGOS: Adecuado contraste de la arteria pulmonar y sus ramas, no se observa defectos de llene sugerentes de trombos. Tronco de la arteria pulmonar de calibre normal. Corazón de tamaño conservado, no se observa derrame pericárdico. Aorta torácica permeable y de calibre normal, con placas de ateroma parcialmente calcificadas. No se identifica adenopatías mediastínicas. No se observa derrame pleural. Ascenso del hemidiafragma derecho. Vía aérea principal permeable, con engrosamiento difuso de las paredes bronquiales y secreciones en los bronquios subsegmentarios del lóbulo inferior izquierdo. Atelectasia de gran parte de los lóbulos inferiores y del lóbulo medio. Moderado enfisema pulmonar paraseptal y centrolobulillar, con algunas bulas apicales derechas de hasta 5 cm. No se identifica nódulos pulmonares sospechosos. Esqueleto torácico sin lesiones destructivas. Sonda enteral con loop distal y extremo en el tercio inferior del esófago.
IMPRESIÓN: Sin evidencias de tromboembolismo pulmonar. Atelectasia de lóbulos inferiores. Moderado enfisema pulmonar. Ateromatosis aortocoronaria. Sonda enteral mal posicionada.